Tomografía computada de tórax
Hallazgos: Árbol traqueo-bronquial principal permeable. Pulmones adecuadamente insuflados, sin imágenes de condensación. Trazas de enfisema pulmpnar centroacinar. Nódulo pulmonar sólido de 8 mm en el segmento apical del lóbulo superior derecho (imagen 100). Nódulo sólido subpleural de morfología poligonal en el lóbulo medio de 4 mm (imagen 153), que puede corresponder a un linfonodo intrapulmonar. Superficies pleurales y pericardio sin alteraciones. Corazón de tamaño normal. Calcificaciones en vasos coronarios. Grandes vasos mediastínicos de trayecto y calibre normales. Ateromatosis cálcica aórtica. No se observan linfonodos mediastínicos aumentados de tamaño. Esqueleto torácico sin lesiones evidentes. Pequeño nódulo tiroideo izquierdo de 5 mm. Reservorio de quimioterapia en región pectoral izquierda, con extremo distal del catéter en vena cava superior.
Impresión diagnóstica: Nódulo sólido pulmonar derecho de aspecto sospechoso dado antecedentes. Puede ser controlado en tres meses o evaluar con PET CT. Trazas de enfisema pulmonar. Ateromatosis aortocoronario. Pequeño nódulo tiroideo izquierdo.